Hallazgos:
Examen técnicamente adecuado, con buena opacificación de la arteria pulmonar y sus ramas. No se observan defectos de llene en el árbol arterial pulmonar compatibles con trombos. Tronco de la arteria pulmonar de 28 mm de diámetro. Corazón de tamaño aumentado, con relación VD/VI < 1. Grandes vasos mediastínicos sin alteraciones. No se observan linfonodos mediastínicos aumentados de tamaño. Leve derrame pleural bilateral, asociado a atelectasia parcial del lóbulo inferior derecho. Pericardio sin alteraciones. Árbol traqueo-bronquial principal permeable. No se observan imágenes de condensación ni nódulos pulmonares sospechosos. Cambios degenerativos de la columna dorsolumbar. No se observan lesiones óseas destructivas ni infiltrativas. Suturas metálicas esternales.

Impresión:
Examen sin evidencias de tromboembolismo pulmonar. Derrame pleural bilateral, asociado a atelectasia parcial del lóbulo inferior derecho.